TC de tórax

Descripción de hallazgos:
Árbol traqueo-bronquial principal permeable. No se observa imágenes de condensación. Tenue opacidad vidrio esmerilado del lóbulo superior derecho de aspecto residual. Superficies pleurales y pericardio sin alteraciones. Corazón de tamaño normal. Ateromatosis cálcica de las arterias coronarias. Grandes vasos mediastínicos de trayecto y calibre normales. Linfonodos mediastínicos e hiliares levemente aumentados de tamaño, todos ellos menores de 10 mm. No se observa el lóbulo tiroideo izquierdo. No se evidencian lesiones óseas traumáticas ni infiltrativas. Leve espondilosis dorsal baja.

Impresión:
Linfonodos mediastínicos e hiliares levemente aumentados de tamaño.